Informe de TC de tórax

Hallazgos:
Vía aérea central permeable. No se observa condensaciones. Ha aparecido pequeño nódulo de 2 mm en el segmento basal anteromedial del lóbulo inferior izquierdo (181). Ha aumentado de densidad a un pequeño nódulo de 2 mm del segmento apicoposterior de lóbulo superior izquierdo (imagen 65). Otros pequeños nódulos menores de 5 mm, sin cambios.- Trazas de enfisema pulmonar centrolobulillar. Las superficies pleurales y pericardio sin alteraciones. Corazón de tamaño normal. Calcificación de las arterias coronarias. Grandes vasos mediastínicos de calibre y trayecto conservado. Ateromatosis parcialmente calcificada del cayado de la aorta y origen de la subclavia izquierda. Las adenopatías hiliares segmentarias ubicadas adyacentes a la vena pulmonar inferior derecha (imagen 175) y a la vena segmentaria lingular (imagen 148) persisten de similar tamaño, así como el resto de las adenopatías mediastínicas e hiliares izquierdas. Aumento de tamaño de las lesiones de patrón mixto en los cuerpos vertebrales de T9, T10 y T11, con compromiso de la plataforma inferior del cuerpo vertebral de T11, la mayor mide actualmente 33 mm. También se observan algunos focos osteoblásticos de la metáfisis humeral izquierda y del manubrio y cuerpo esternal, no visualizados en estudio previo. Fractura no desplazada del séptimo arco costal derecho conocida, con mayor reacción perióstica.

Impresión:
Aumento de tamaño de los implantes óseos secundarios en cuerpos vertebrales torácicos bajos y costal derecho y aparición de focos osteoblásticos humerales izquierdos y esternales. Resto del examen sin cambios significativos.